TC de tórax

Descripción de hallazgos:
Tráquea y bronquios principales permeables, con contenido en tráquea. Atelectasias subsegmentarias en lóbulos inferiores. Opacidades nodulares centrolobulillares de distribución predominante peribronquial hacia regiones posteriores de los lóbulos superiores, lóbulo medio y en segmentos basales posteriores, medial y anteromedial de lóbulos inferiores. Pequeños focos de relleno alveolar y de vidrio esmerilado ejemplo en segmentos basales posteriores de los lóbulos inferiores y en segmento posterior del lóbulo superior derecho. Estos cambios se asocian engrosamiento bronquial de predominio hacia los lóbulos inferiores. No identifico derrame pleural ni neumotórax. Corazón de tamaño normal. Leve derrame pericárdico. Grandes vasos mediastínicos de trayecto y calibre normales. Ateromatosis calcificada coronaria, aortica y de vasos supraaórtico. Catéter venoso central derecho con extremo distal en vena cava superior. Adenopatía paratraqueal inferior izquierda de 13 mm. Esqueleto torácico sin lesiones agresivas evidentes. Cambios postquirúrgicos en unión gastroesofágica.

Impresión:
Bronquiolitis infecciosa con algunos pequeños focos de relleno alveolar bilaterales de aspecto infeccioso inflamatorio. Dado su distribución considerar la posibilidad de un origen aspirativo. Leve derrame pericárdico. Ateromatosis aortocoronaria y supraaórtica. Adenopatía paratraqueal inferior izquierda, posiblemente reactiva.